Tomografía computada de tórax
Hallazgos: Árbol traqueo-bronquial principal permeable. Extenso enfisema centrolobulillar y para septal izquierdo. Disminución de volumen del pulmón derecho, con cambios cicatrizales apicales. Gran masa pulmonar derecha, heterogénea con algunas calcificaciones en su interior, de aspecto neoplásico que ocupa gran parte del lóbulo inferior predominantemente segmento superior y basales posterior de 15 x 8 x 9 cm., con aparente compromiso de los bronquios segmentarios para este lóbulo. Se observan además dos lesiones más pequeñas de similares características apicales izquierda de 10 y 25 mm respectivamente. Engrosamiento de los septos interlobulillares basales derechos, que puede estar en el contexto de linfangitis carcinomatosa. Corazón de tamaño normal. Grandes vasos mediastínicos de trayecto y calibre normales, con placas calcicas parietales en arco aórtico. Adenopatias paratraqueales, hiliares derechas y subcarinales de hasta 15 mm de diámetro menor.
Impresión diagnóstica: Gran masa pulmonar derecha, de aspecto neoplásico con aparente compromiso de bronquios segmentarios. Engrosamiento de los septos interlobulillares basales derechos, que puede estar en el contexto de linfangitis carcinomatosa. Nódulos pulmonares izquierdos. Adenopatias mediastínicas e hiliares derechas. Extenso enfisema centrolobulillar y para septal.